Hallazgos:
Árbol tráqueo bronquial principal permeable. Opacidad hipo ventilatoria basal posterior bilateral que se revierte al adquirir en prono. Sin imágenes de condensaciones ni nódulos pulmonares sospechosos. Superficies pleural y pericárdica sin alteraciones. Corazón de tamaño normal. Grandes vasos mediastínicos de calibre y trayecto normales. No se observa linfonodos mediastínicos aumentados de tamaño. Esqueleto torácico sin lesiones destructivas ni infiltrativas.

Impresión:
Examen sin hallazgos patológicos.